TC de tórax
Hallazgos: Tráquea y bronquios permeables, de calibre normal. Enfisema centro-lobulillar y paraseptal mayor en los lóbulos superiores. No se observan focos de condensación ni nódulos. Superficies pleurales normales. Grandes vasos de trayecto y calibre conservado. Placas de ateroma en la pared aórtica. Corazón de tamaño normal. Pericardio sin alteraciones. Linfonodos hiliares y mediastínicos de tamaño normal. No se observan lesiones óseas destructivas.
Impresión: Examen sin hallazgos sugerentes de diseminación secundaria en el tórax. Enfisema pulmonar.